TOMOGRAFÍA COMPUTADA DE TÓRAX
HALLAZGOS: Árbol traqueo-bronquial principal permeable. Atelectasias bibasales subsegmentarias. No se identifican imágenes de condensación ni nódulos mayores de 5 mm. No se identifica derrame pleural. Corazón de tamaño normal, con relación VD/VI < 1. Pericardio sin alteraciones. Tronco de la arteria pulmonar algo aumentado de calibre mide 34 mm de diámetro. En este estudio no dirigido se identifica un defecto de llene central de la arteria segmentaria basal posterior del lóbulo inferior derecho con dilatación focal de esta, compatible con trombo reciente. El resto de los grandes vasos mediastínicos de trayecto y calibre normales. Ateromatosis parcialmente calcificado aortocoronaria. Dilatadas No se observan linfonodos mediastínicos aumentados de tamaño. Esqueleto torácico sin lesiones traumáticas ni destructivas evidentes por este método de estudio.
IMPRESIÓN DIAGNÓSTICA: Hallazgos compatibles con tromboembolismo pulmonar de aspecto reciente segmentario basal derecho según lo descrito, sin signos de sobrecarga ventricular derecha. Resto del examen sin hallazgos de significado patológico.